TC de tórax
Hallazgos: Árbol traqueo-bronquial principal permeable. Foco de condensación- atelectásico en lóbulo inferior izquierdo. Algunas opacidades centrolobulillares y con morfología árbol en brote en el lóbulo inferior derecho. No se observan nódulos de aspecto sospechoso. Leve derrame pleural bilateral mayor izquierda. Corazón de tamaño normal. Escaso derrame pericárdico. Grandes vasos mediastínicos de trayecto y calibre normales. No se observan linfonodos mediastínicos aumentados de tamaño. Esqueleto torácico sin lesiones óseas traumáticas ni infiltrativas evidentes.
Impresión: Foco de condensación atelectásico basal izquierdo y signos de bronquiolitis infecciosa en el lóbulo inferior derecho. Leve derrame pleural bilateral.